Informe de TC de tórax
Descripción de hallazgos: Vía aérea principal permeable. Secreciones en el lumen de la tráquea. Tubo endotraqueal bien posicionado, con extremo distal a 22 mm de la carina. El parénquima pulmonar exhibe múltiples pequeños nódulos de distribución aleatoria y difusa, que comprometen ambos campos, confluentes en los lóbulos superiores. Escaso derrame pleural bilateral. Corazón de tamaño normal. No se observa derrame pericárdico. Grandes vasos mediastínicos de trayecto y calibre normales. No se observa linfonodos mediastínicos aumentados de tamaño. Esqueleto torácico sin lesiones infiltrativas. Sonda enteral con extremo distal avanzado a abdomen. Glándula tiroides heterogénea. Catéteres (2) yugulares derechos, con extremos en vena cava superior.
Impresión: Patrón micronodular pulmonar bilateral, compatible con diseminación miliar. Escaso derrame pleural bilateral.